TC DE TÓRAX
DESCRIPCIÓN DE HALLAZGOS: Árbol traqueo-bronquial principal permeable. Pulmones sin imágenes de condensación. En el lóbulo inferior derecho se observan dos nódulos, de 4 mm en el segmento basal medial (imagen 180) y de 2 mm en el segmento basal lateral (imagen 197). Superficies pleurales y pericardio sin alteraciones. Corazón de tamaño normal. Grandes vasos mediastínicos de trayecto y calibre normales. No se observan linfonodos mediastínicos aumentados de tamaño. En el arco costal anterior de la 6° costilla derecha, se observa una lesión mixta de aspecto agresivo, que adelgaza la cortical interna y genera reacción perióstica.
IMPRESIÓN: Nódulos pulmonares basales derechos, de naturaleza indeterminada. Lesión costal derecha de aspecto agresivo.